Hallazgos:
Árbol tráqueo-bronquial principal permeable. Grandes vasos mediastínicos de trayecto y calibre normal. Pulmones bien insuflados. Múltiples opacidades nodulares, centrolobulillares, en vidrio esmerilado, bilaterales, que respetan ápices y periferia de ambos pulmones. No se observa derrame pleural. No se observa linfonodos mediastínicos aumentados de tamaño. Corazón de tamaño normal.

Impresión diagnóstica:
Opacidades nodulares bilaterales en vidrio esmerilado, que pueden corresponder a signos de hemorragia alveolar o bronquiolitis celular.